Tomografía computada de tórax
Hallazgos: Corazón y vasos del mediastino de calibre normal, moderada calcificación del arco aórtico. No observo adenopatías mediastínicas. Superficies pleurales libres, sin derrame pleural. Pericardio fino y sin derrame. Pulmones regularmente insuflados, mínimo enfisema en lóbulos superiores, tenue alteración intersticial inespecífica hacia ambas bases. No se demostró nódulos mayores de 4 mm.
Impresión: Ateromatosis aórtica. Tenue alteración pulmonar intersticial inespecífica basal. Mínimo enfisema.